Informe de TC de tórax

Descripción de hallazgos:
Árbol tráqueo-bronquial principal permeable. Grandes vasos mediastínicos de trayecto normal. Aorta ascendente de 41 mm de diámetro. Aorta descendente de 30 mm de diámetro. Tronco de la arteria pulmonar de 32 mm de diámetro. Ateromatosis aórtica y coronarias. Marcapaso bicameral con extremos distales en aurícula derecha y ventrículo derecho. Pulmones bien insuflados, con focos de condensación y áreas de vidrio esmerilado multilobar bilateral. Derrame pleural bilateral, mayor a derecha. Signos de engrosamiento del intersticio axial y periférico. Patrón reticular en ambas bases con bronquioloectasias por tracción y osificacion dendritiforme en ambas bases, mayor a derecha. . Linfonodos mediastínicos aumentados de tamaño, el mayor de los cuales es pretraqueal y mide 16 mm. Corazón aumentado de tamaño. Quiste simple renal derecho. Espondilosis dorsal.

Impresión:
Condensacion pulmonar multifocal, posiblemente de naturaleza infecciosa. Derrame pleural bilateral mayor a derecha. Enfermedad pulmonar intersticial con elementos de fibrosis y osificación dendritiforme. Ateromatosis aórtica y coronaria.